INFORME DE TC DE TÓRAX

HALLAZGOS:
Árbol traqueo bronquial principal permeables. Pulmones adecuadamente insuflados. No se observan focos de condensación. Enfisema paraseptal biapical de predominio a derecha, con bulas de hasta 28 mm en el segmento apical del lóbulo superior derecho. Opacidad pulmonar apical derecha probablemente cicatricial, sin cambios significativos respecto a estudio previo. Nódulo calcificado benigno en el lóbulo medio. Superficies pleurales sin alteraciones. Corazón de tamaño normal. Pericardio sin alteraciones. Grandes vasos mediastínicos de trayecto y calibre normales. Placas de ateroma calcificadas en el arco aórtico, origen de tronco supraaórticos y coronarias. No se identifican linfonodos mediastínicos aumentados de tamaño. Osteopenia difusa.

IMPRESIÓN DIAGNÓSTICA:
Foco de ocupación apical derecho, de aspecto cicatricial, sin cambios significativos respecto a estudio previo. Enfisema pulmonar sin cambios significativos.